Tomografía computada de tórax

Hallazgos:
Tráquea y bronquios principales permeables. Traqueocele posterolateral derecho de 15 mm, sin signos de complicación. No se identifican imágenes de condensación ni nódulos pulmonares de aspecto sospechoso. Pequeña opacidad nodular paracisural de 2 mm en el lóbulo medio (imagen 121), con el aspecto un linfonodo intrapulmonar. Grandes vasos mediastínicos de calibre y trayecto conservados. Superficies pleurales y pericardio sin alteraciones. Corazón de tamaño normal. No se identifican adenopatías mediastínicas ni axilares. Esqueleto torácico sin lesiones de aspecto agresivo. Dos pequeñas imágenes escleróticas en cabeza humeral derecha de hasta 10 mm, con densidad de 1243 UH, con las características de focos de enostosis.

Impresión:
Examen sin signos de diseminación de primario conocido.